DESCRIPCIÓN DE HALLAZGOS:
Artefacto de movimiento. Adecuado contraste arteria pulmonar y ramas principales. No se observa defectos de llene sugerentes de trombos. Tronco de a arteria pulmonar de calibre normal, mide aproximadamente 21 mm. Corazón de tamaño normal con una relación VD/VI menor a 1. Leve cantidad de líquido pericárdico. Aorta torácica permeable y de calibre conservado. Linfonodos mediastínicos de tamaño normal. Vía aérea principal permeable. Focos de condensación en los lóbulos inferiores. Leve derrame pleural bilateral mayor a izquierda. No se observa neumotórax. Reservorio de quimioterapia en pared torácica anterior izquierda con catéter con extremo insinuado en vena cava superior.

IMPRESIÓN DIAGNÓSTICA:
Examen sin evidencias de tromboembolismo pulmonar. Leve a moderado derrame pleural bilateral. Atelectasia y condensación en los lóbulos inferiores asociado al derrame